HALLAZGOS: Pulmones adecuadamente insuflados. Engrosamiento pleural apical derecho, de aspecto secuelar asociado a cambios fibróticos en el parénquima subyacente, posiblemente en contexto post actínicos. No se observan focos de condensación ni nódulos pulmonares sospechosos. Nódulo calcificado, benigno en el segmento superior de la língula. Moderado enfisema centrolobulillar de predominio en lóbulos superiores. Resto de la superficie pleural y superficie pericárdica sin alteraciones. Grandes vasos mediastínicos de calibre y trayecto normales. Corazón de tamaño normal. No se identifican linfonodos mediastínicos mayores de 10 mm. No se identifican lesiones óseas de aspecto infiltrativo. Mínima espondilosis dorsal. Signos de mastectomía derecha. Prótesis mamaria derecha.
IMPRESIÓN: Examen sin evidencia de diseminación intratorácica de primario conocido. Engrosamiento pleural apical derecho asociado a cambios de aspecto postactínico en el parénquima subyacente.